Tomografía computada de tórax
Hallazgos: Árbol traqueo-bronquial principal permeable, con algunas secreciones mucosas. Persiste importante disminución de volumen del pulmón derecho, con opacidades compatibles con atelectasias redondas en el lóbulo medio e inferior y leve derrame pleural ipsilateral, sin cambios. Han aparecido opacidades en vidrio esmerilado y focos de condensación en ambos pulmones, asociado a septos interlobulillares engrosados, particularmente en lobulo superior izquierdo. Moderado derrame pleural a izquierda. Escaso enfisema centrolobulillar en lóbulos superiores, sin cambios. Corazón de tamaño normal. Pequeñas calcificaciones pericárdicas. Ateromatosis coronaria. Grandes vasos mediastínicos de trayecto y calibre normales. Ateromatosis aórtica y origen de los troncos supra aórticos. No se observan linfonodos mediastínicos aumentados de tamaño. Signos de daño hepático crónico y ascitis. Lesiones focales hipodensas en el lóbulo izquierdo de similar que tamaño que en estudios previos.
Impresión: Focos de relleno alveolar en vidrio esmerilado bilaterales, que pudieran estar en contexto de cuadro infeccioso. Moderado derrame pleural izquierdo. Atelectasias redondas en lóbulo medio e inferior derecho, y leve derrame pleural ipsilateral, sin cambios significativos respecto al estudio previo. Mínimo enfisema pulmonar.